Informe de TC de tórax

Hallazgos:
Árbol traqueo bronquial principal permeable. Estructuras vasculares mediastínicas sin alteraciones. No se observa linfonodos mediastínicos aumentados de tamaño. Grandes vasos mediastínicos sin alteraciones. No se observa nódulos pulmonares. Cámaras cardíacas de tamaño normal.

Impresión diagnóstica:
Sin signos sugerentes de diseminación intratorácica de su enfermedad de base.